Informe de TC de tórax
Descripción de hallazgos: Traquea y bronquios principales permeables. Campos pulmonares bien expandidos . Tenue engrosamiento septal en lóbulo superior izquierdo a nivel del segmento anterior . No hay condensaciones. No se observa derrame pleural. Corazón de tamaño normal limite. Severa calcificación de la válvula aortica . No hay derrame pericardio .
Impresión: Hallazgos en lóbulo superior izquierdo pueden ser post actinicos. Válvula aortica calcificada severamente.